Informe de TC de tórax
Hallazgos: Árbol tráqueo-bronquial principal permeable. Grandes vasos mediastínicos de trayecto y calibre normal. Pulmones bien insuflados, sin sombras de condensación. Se encuentran nódulos en los siguientes segmentos: · Anterior del lobulo superior derecho: 6 mm. · Anterior del lobulo superior derecho: 2 mm. · Cisura menor: 3 mm · Apicoposterior de lobulo superior izquierdo: 3 mm. (calcificado). · Lateral del lobulo medio: 2 mm. (calcificado). · Apicoposterior LSI: 3 mm. (calcificado). Todos los nódulos se observan del mismo tamaño que en examen previo No se observa derrame pleural. Linfonodos mediastínicos de tamaño normal. Corazón de tamaño normal. Artrodesis de columna dorsal de T2 a T7.
Impresión: Nódulos pulmonares sin cambios al comparar con examen anterior.